Hallazgos:
Pulmones adecuadamente insuflados. No se observa focos de condensación. Nódulo de segmento basal antero-medial de LII de 5 mm (imagen 187), sin cambios. Nódulo en segmento anterior de LSD de 6 mm (imagen 125), sin cambios respecto a examen previo. Linfonodo cisural derecho sin variación. No se observa otros nódulos mayores a 4 mm. Superficie pleural y pericárdica sin alteraciones. Corazón de tamaño normal. Grandes vasos de calibre y trayecto normales. Ateromatosis aórtica, supra-aórtica y en plano de válvula aórtica. No se observa linfonodos mediastínicos ni axilares aumentados de tamaño. Esqueleto torácico sin lesiones traumáticas ni destructivas. Imagen calcificada en mama izquierda. Pequeña hernia hiatal por deslizamiento.

Impresión diagnóstica:
Pequeños nódulos pulmonares sin cambios respecto a estudio previo. Ateromatosa aórtica. Hernia hiatal.